TC DE TÓRAX

DESCRIPCIÓN DE HALLAZGOS:
Árbol traqueo-bronquial principal permeable. Leve engrosamiento bronquial biliateral. Persisten los focos de condensación periféricos mal definidas y las tenues opacidades en vidrio esmerilado bilaterales, algunos de ellos con mayor componente condensante como por ej las ubicadas en el segmento superior del LII. No han aumentado de tamaño en forma significativa ni han aparecido nuevos focos. Atelectasias subsegmentarias bilaterales sin cambios. No se observa derrame pleural ni pericardico. Corazón de tamaño normal. Grandes vasos mediastínicos de calibre conservados. Ateromatosis aortica y de vasos supraaórticos. Persiste sin variación el tejido de partes blandas hiliar bilateral, con leve efecto de masa sobre estructuras vasculares y atelectasia parcial del lóbulo medio. No se observan linfonodos mediastinicos mayores de 10 mm. Resto sin cambios.

IMPRESIÓN DIAGNÓSTICA:
Pequeñas opacidades de relleno alveolar y en vidrio esmerilado periféricos bilaterales sin cambios significativos, inespecíficos, que pueden tener origen inflamatorio. Resto sin cambios.